Tomografía computada de tórax

Descripción de hallazgos:
Árbol traqueo-bronquial principal permeable. Resolución casi completa de las condensaciones pulmonares y de las opacidades pulmonares en vidrio esmerilado difusas bilaterales, persistiendo tenues opacidades en vidrio esmerilado centrolobulillares en el segmento posterior del LSD y en el segmento superior del LII. Atelectasia subsegmentaria basal izquierda. No se identifican nódulos sospechosos. Resolución del derrame pleural bilateral. Corazón de tamaño normal. Pericardio sin alteraciones. Calcificaciones coronarias y de los planos valvulares aórtico y mitral. Grandes vasos mediastínicos de trayecto normal. Tronco arteria pulmonar de 30 mm. Ateromatosis mixta aórtica y de vasos supraaórticos. Drenaje venoso anómalo parcial del lóbulo superior izquierdo a vena innominada. No se observan linfonodos mediastínicos ni axilares aumentados de tamaño. Esqueleto torácico sin lesiones infiltrativas ni traumáticas. Cambios degenerativos de la columna dorsal.

Impresión:
Resolución casi completa de los signos de hemorragia alveolar. Resto del examen sin nuevos hallazgos que consignar.